INFORME DE TC DE TÓRAX
HALLAZGOS: Aorta ascendente de calibre normal. Disección aórtica tipo B que s origina a distal al nacimiento de la subclavia izquierda y se extiende hasta la arteria ilíaca común izquierda. Endo-prótesis que cubre desde el cayado aórtico hasta la aorta descendente a la altura de la carina, sin signos de migración. Esta prótesis cubre el nacimiento de la arteria subclavia izquierda, la que sin embargo se observa permeable. La aorta cubierta por la endoprótesis presenta trombosis del lumen falso en la región del cayado y flujo retrógrado por el lumen falso en la región distal a la endoprótesis. Luego se observa un área de trombosis del lumen falso y posterior recanalización distal a través de comunicaciones entre el lumen verdadero y el lumen falso. Persiste disminución del flujo precoz del riñón izquierdo, el cual se perfunde a través del lumen falso. El resto de la arteria abdominal se observan permeables, de calibre normal, perfundidas a través del lumen verdadero. La aorta ha aumentado levemente sus diámetros. Mide 52 mm. a nivel del cayado aórtico y aorta descendente proximal. En la región media y distal mide hasta 45 mm. La aorta abdominal tiene un diámetro de hasta 40 mm. Circulación pulmonar conservada. Corazón sin variaciones. Parénquima pulmonar de estructura normal, sin focos de condensación o nódulos sospechosos. Opacidades de aspecto atelectásico en la base del hemitórax izquierdo. Hígado con quistes en su espesor. Vesícula distendida con una imagen densa en su interior sospechosa de un cálculo que mide 7 mm. Páncreas, bazo y glándulas suprarrenales normales. Riñones de morfología y tamaño conservado, con quistes en su espesor. En el tubo digestivo no se observan engrosamientos parietales o dilatación.
IMPRESIÓN DIAGNÓSTICA: Control disección aórtica tipo B con leve aumento del diámetro de la aorta torácica al comparar con estudio previo. Endoprótesis proximal en el cayado aórtico y aorta descendente proximal sin cambios. Quistes hepáticos y renales. Leve hipo-perfusión del riñón izquierdo, sin cambios al comparar con estudio previo.